Informe de TC de tórax

Descripción de hallazgos:
Examen técnicamente adecuado, con buena opacificación de la arteria pulmonar y sus ramas. No se observan defectos de llene en el árbol arterial pulmonar compatibles con trombos. Tronco de la arteria pulmonar de 28 mm de diámetro, sin cambios. Cámaras cardiacas de tamaño conservado, con relación VD/VI < 1. Pericardio fino. Ateromatosis parcialmente calcificada aortica, en troncos supraaórticos y arterias coronarias. Vía venosa central izquierda, de inserción periférica con extremo distal en vena innominada. No han aparecido linfonodos mediastínicos aumentados de tamaño. Resolución del derrame pleural. Árbol traqueo-bronquial principal permeable. Traqueostomía, con extremo distal a 36 mm de la carina. Focos de condensación bilaterales de similar distribución, exhiben menor extensión y densidad pero mayor dilatación bronquial, de predominio hacia los segmentos basales. Persiste la disminución de volumen de los lóbulos inferiores. Sonda enteral con extremo distal avanzado a abdomen. Esqueleto torácico sin lesiones traumáticas ni destructivas.

Impresión:
Examen sin evidencias de tromboembolismo pulmonar. Disminución de la neumonía multifocal bilateral, persistiendo los signos de organización. Resolución del derrame pleural. Resto del estudio sin cambios significativos.